INFORME DE TC DE TÓRAX
HALLAZGOS: Árbol traqueobronquial principal permeable. Se han sumado varios nódulos pulmonares bilaterales de hasta 8 mm, algunos de ellos rodeados de vidrio esmerilado, en contacto con estructuras vasculares. Foco de condensación pulmonar en el segmento basal medial del lóbulo inferior derecho, Ha aumentado significativamente de tamaño. Se observa marginado parcialmente por vidrio esmerilado. Banda atelectasica yuxtadiafragmatica en el LII. Pequeños quistes pulmonares aéreos de pared fina de hasta 12 mm en el lóbulo inferior izquierdo. No se observa derrame pleural ni neumotórax. Corazón de tamaño normal. No se identifica derrame pericárdico. Grandes vasos mediastínicos de calibre normal. Escasa ateromatosis aórtica. Catéter venoso de inserción periférica derecho con extremo distal en unión cavoatrial. No se observan linfonodos mediastínicos, hiliares ni axilares aumentados de tamaño. Esqueleto torácico sin lesiones de aspecto agresivo. Nódulo tiroideo derecho de aproximadamente 18 mm, sin cambios.
IMPRESIÓN: Foco de condensación del LID y nódulos pulmonares bilaterales, que por sus características, evolución y contexto clínico pueden corresponder a una infección fúngica angioinvasiva.